Descripción de hallazgos: Como hallazgo principal de estudio se observa una colección hemática subescapular izquierda, con nivel líquido-líquido y contenido espontáneamente hiperdenso, de 75 x 45 x 75 mm en sus diámetros transverso, anteroposterior y longitudinal, respectivamente, con sangrado activo de tipo arterial, posiblemente en relación a la arteria subescapular. Se asocia a infiltración hemática en los tejidos blandos adyacentes en la pared torácica izquierda, ambos determinan disminución de amplitud del hemitórax ipsilateral. Aorta torácica de calibre normal, origen conjunto de arteria innominada la carótida izquierda. Reservorio subcutáneo en pared torácica superior derecha con extremo en vena cava superior. Corazón de tamaño normal, no hay derrame pericárdico. Arteria pulmonar y ramas centrales permeables. No observo derrame pleural ni pericárdico. Alteración esquelética difusa, con fracturas costales bilaterales. Vía aérea central permeable, tubo traqueal con su extremo insinuado en bronquio derecho.
Impresión: Hematoma de la pared torácica de la región dorsal izquierda con sangrado activo. Intubación mono bronquial derecha. Atelectasias bibasales.